Hallazgos:
Tráquea y bronquios principales permeables. Leve engrosamiento de las paredes bronquiales, especialmente en los lóbulos inferiores. Persisten sin cambios algunos focos de relleno alveolar peribroncovasculares asociados a leve dilatación bronquial en los lóbulos superiores, segmento superior del lóbulo inferior izquierdo y, en menor medida en el lóbulo medio. Se han resuelto los focos de relleno alveolar y densidades centrolobulillares del lóbulo inferior derecho, persistiendo escasas opacidades centrolobulillares en vidrio esmerilado en el segmento basal medial. Han aparecido focos de condensación y nódulos centrolobulillares, algunos con morfología "en árbol en brote" en el lóbulo inferior izquierdo, especialmente en el segmento basal posterior. Quiste aéreo en el segmento apical del lóbulo superior derecho de 13 mm, sin cambios. No se observa derrame pleural. Material de sutura de la base pulmonar izquierda y en lóbulos superiores. Grandes vasos mediastínicos permeables y de calibre conservado. Corazón de tamaño normal. No se observa derrame pericárdico. No se observa adenopatías hiliares o mediastínicas. Algunos linfonodos axilares de tamaño normal pero con aumento de la densidad del tejido adiposo adyacente, de aspecto inflamatorio. Pequeña imagen densa de 5 mm en vena subclavia izquierda, inespecífica. No se observa lesiones óseas destructivas.

Impresión:
Focos de condensación y signos de bronquiolitis infecciosa en el lóbulo inferior izquierdo. Resolución casi completa del compromiso alveolar del lóbulo inferior derecho. Focos de condensación de lóbulos superiores, que por sus características, sugieren neumonía organizada.